Descripción de hallazgos: Árbol traqueo-bronquial principal permeable. No se identifican imágenes de condensación. Broncocele en el segmento anterior del lóbulo superior derecho (imagen 118) y en el segmento basal anterior del lóbulo inferior derecho (imagen 201), con calcificaciones adyacentes, sin cambios respecto a estudio previo. Nódulo subpleural de 6 mm en el segmento basal lateral del lóbulo inferior izquierdo (imagen 167), posiblemente linfonodo, sin cambios. Nódulo calcificado subpleural de 5 mm en el segmento basal posterior del lóbulo inferior izquierdo, beningo, sin cambios. Pequeñas calcificaciones de hasta 2 mm en los segmentos apical y anterior del lóbulo superior derecho, sin cambios. Superficie pleural y pericardio sin alteraciones. Corazón de tamaño conservado. Grandes vasos mediastínicos de calibre conservado. Aorta elongada, con placas ateromatosas calcificadas en arco aórtico y aorta descendente. También presenta placas calcificadas en tronco braquiocefálico izquierdo. No se observan linfonodos mediastínicos son aumentado de tamaño. Pequeña hernia hiatal por deslizamiento, sin cambios. Hipercifosis dorsal, con aumento del diámetro anteroposterior del tórax. Cambios degenerativos de columna dorsal. Fracturas por hundimiento de la plataforma superior de los cuerpos vertebrales de T12 y L2, sin cambios. No se observan lesiones de aspecto infiltrativo.
Impresión diagnóstica: Examen sin hallazgos sugerentes de diseminación en el tórax. Broncoceles derechos, sin cambios. Ateromatosis aórtica y de vasos supraaórticos. Pequeña hernia hiatal, sin cambios.